Descripción de hallazgos:
Artefacto por movimiento respiratorio, que disminuye la calidad de imagen. Vía aérea principal permeable. Secreciones en la tráquea proximal. Han disminuido significativamente de extensión los focos de condensación de lóbulos inferiores y del lóbulo superior derecho descritos en examen previo, actualmente corresponden a relleno alveolar pequeño y opacidades en vidrio esmerilado. Derrame pleural laminar bilateral. Leve enfisema pulmonar paraseptal. Leve engrosamiento septal liso pulmonar bilateral. Grandes vasos mediastínicos permeables. Placas de ateroma calcificadas parietales aórticas y en troncos supraaórticos. Corazón de tamaño conservado. No se observa derrame pericárdico. Extensas calcificaciones en arterias coronarias. No se identificaron adenopatías. Algunos linfonodos calcificados en el mediastino. Sonda enteral avanzada a estómago. Catéter yugular derecho con extremo distal en vena cava superior. Sin lesiones óseas de carácter agresivo.

Impresión:
Disminución del compromiso alveolar multifocal. Derrame pleural laminar bilateral. Ateromatosis aortocoronaria. Leves signos de edema pulmonar.